TOMOGRAFÍA COMPUTADA DE TÓRAX
DESCRIPCIÓN DE HALLAZGOS: Tubo endotraqueal a 3 cm de la carina, permeable. Sonda nasoenteral avanzada a abdomen. Bronquios principales permeables. Condensación atelectásica del lóbulo inferior derecho y del segmento posterior del lóbulo superior ipsilateral, asociado s engrosamiento septal interlobulillar. Moderado derrame pleural derecho y leve a izquierda. Vasos mediastínicos de calibre conservado. La arteria pulmonar mide 20 mm, la aorta ascendente 28 mm y la descendente 19 mm. Adenopatías prevasculares, subcarinales, de cadena mamaria interna, paracardiacas derechas y yuxtadiafragmaticas bilaterales de hasta 13 mm de diámetro menor. Estructura ósea sin alteraciones significativas.
IMPRESIÓN: Derrame pleural bilateral mayor a derecha. Condensación atelectásica en lóbulos inferiores y el segmento posterior del LSD. Adenopatías mediastínicas y parietales.